Tomografía computada de tórax
Hallazgos: Tráquea y bronquios permeables. Atelectasia y bronquiectasias en el segmento anterior y posterior del lóbulo superior derecho asociado a atrapamiento aéreo en este último segmento. No se observan nódulos pulmonares ni focos de condensación. Superficies pleurales normales. Grandes vasos de trayecto y calibre conservado. Placa de ateroma en la pared del cayado aórtico y aorta descendente. Corazón aumentado de tamaño. Linfonodos mediastínicos sin alteraciones.
Impresión diagnóstica: Atelectasia y bronquiectasias en segmento anterior y posterior del lóbulo superior derecho. Ateromatosis aórtica. Cardiomegalia.